TOMOGRAFÍA COMPUTADA DE TÓRAX

DESCRIPCIÓN DE HALLAZGOS:
Vía aérea principal permeable. Moderado derrame pleural izquierdo, con densidad cercana al agua, sin signos de loculación ni realce pleural. Atelectasia completa del LII. Engrosamiento septal y del intersticio axial pulmonar bilateral, especialmente en el LID. Nódulo pulmonar alargado de 9 mm en el segmento superior del LID, sin cambios. Otros pequeños nódulos pulmonares derechos menores de 5 mm. Imagen quística subpleural de 16 mm en el LSD, inespecífica. Calcificaciones densas en el parénquima pulmonar del LID y en la superficie pleural basal y ipsilateral. No se observa neumotórax. Endoprótesis en venas yugular derecha y cava superior, con contenido hipodenso que ocupa gran parte del lumen, con paso filiforme del medio de contraste, sin cambios significativos. Restantes vasos mediastínicos permeables. Calcificaciones parietales aórticas. Corazón de tamaño conservado, con aumento de grosor de las paredes del VI. Calcificaciones coronarias. Moderado derrame pericárdico, con leve engrosamiento y realce de las hojas pericárdicas. Linfonodos mediastínicos e hiliares menores de 10 mm, algunos calcificados. Linfonodos axilares derechos aumentados de tamaño hasta 21 mm, asociados a aumento de densidad del tejido adiposo circundante y líquido laminar. Leve líquido libre peritoneal perihepático. Esqueleto torácico sin lesiones infiltrativas.

IMPRESIÓN:
Moderado derrame pleural izquierdo asociado atelectasia lobar inferior izquierda. Signos de edema intersticial pulmonar. Moderado derrame pericárdico de algunos signos de pericarditis. Leve ascitis. Adenopatía y cambios de aspecto inflamatorio axilares derechos. Resto sin variaciones significativas.